TC DE TÓRAX

DESCRIPCIÓN DE HALLAZGOS:
Examen técnicamente limitado por artefacto de movimiento respiratorio. Examen técnicamente adecuado, con buena opacificación de la arteria pulmonar y sus ramas. No se observan defectos de llene en el árbol arterial pulmonar compatibles con trombos. Tronco de la arteria pulmonar de 27 mm de diámetro. Cardiomegalia. Ateromatosis cálcica aórtica, coronaria izquierda, en origen del tronco braquiocefálico y de carótida izquierda Cámaras cardiacas de tamaño conservado, con relación VD/VI < 1. Grandes vasos mediastínicos sin alteraciones. No se observan linfonodos mediastínicos aumentados de tamaño. No se observa derrame pleural ni pericárdico. Árbol traqueo-bronquial principal permeable. Pulmones hipoinsuflados, sin imágenes de condensación ni nódulos mayores a 6 mm. Cambios degenerativos multisegmentarios en la columna dorsal.

IMPRESIÓN:
Examen negativo para TEP. Mínima ateromatosis aortocoronaria, y en origen de tronco braquiocefálico y carotídeo izquierdo.